Tomografía computada de tórax
Descripción de hallazgos: Tráquea y bronquios principales permeables. Enfermedad pulmonar difusa caracterizada por opacidades lineales y reticulares finas de predominio basal y periférico asociado a bronquiectasias por tracción, sin panal, y que respecto a tomografía previa no muestra variaciones significativas. Leve enfisema centro lobulillar asociado. En mediastino el corazón los grandes vasos son de calibre y trayecto normal, hay un pequeño linfonodos paratraqueales y subcarinales sin evidencia de adenopatías. Calcificación leve del arco aórtico. Mínimo derrame pericárdico. La imagen del abdomen superior muestra finas calcificaciones del páncreas concordante con pancreatitis crónica.
Impresión: Enfermedad pulmonar difusa fibrosa, morfológicamente estable al comparar con estudio previo. Mínimo enfisema asociado. Signos de pancreatitis crónica.